Tomografía computada de tórax
Descripción de hallazgos: Árbol traqueo-bronquial principal permeable. Engrosamiento bronquial mayor a derecha. Cicatriz parenquimatosa con dilatación bronquial en el segmento superior del lóbulo inferior derecho. Bronquiectasias bilaterales, mayor número y más destacada en el pulmón derecho. Parénquima pulmonar derecho con disminución de la atenuación principalmente en LID que impresiona corresponder a atrapamiento aéreo. En la base del LID se observa opacidad en vidrio esmerilado de base en la pleura diafragmática , rodeada por finos septos secuelares. Bulas pulmonares derechas de predominio apical. Se observa una lesión excavada en el segmento lateral del lóbulo medio, adyacente a la pleura, que mide 28 x 29 mm de diámetro, de paredes finas e irregulares. Condensación periférica a la lesión. No se observan nódulos sospechosos mayores de 4 mm La pleura adyacente presente leve cantidad de líquido y no evidencia de invasión de la pared torácica. Vidrio esmerilado basal en el lóbulo medio, posiblemente residual de una condensación a este nivel. Corazón de tamaño normal. Pericardio sin alteraciones. Grandes vasos mediastínicos de trayecto y calibre normales. Adenopatía subcarinal de 18 mm de diámetro. Linfonodos hiliares derecho aumentado de tamaño. Esqueleto torácico sin lesiones traumáticas ni infiltrativas evidentes.
Impresión diagnóstica: Condensación excavada en el lóbulo medio en tratamiento. Bronquiectasias y signos de enfermedad obstructiva de la vía aérea periférica, mayor derecha, compatible con una bronquiolitis constrictiva. Se sugiere controlar hasta resolución.